TOMOGRAFÍA COMPUTADA DE TÓRAX

HALLAZGOS:
Árbol tráqueo-bronquial principal permeable. Pulmones sin imágenes de condensación. Nódulo pulmonar subpleural en el segmento superior del LII, mide 4 mm (imagen 146), con aspecto de linfonodo. No se observa nódulos mayores de 5 mm. Las opacidades en banda y en vidrio esmerilado residuales en las bases pulmonares no presentan cambios significativos. Superficies pleurales y pericardio sin alteraciones. Corazón de tamaño normal. Vasos mediastínicos de calibre y trayecto conservado. No se observa linfonodos mediastínicos mayores de 10 mm. Reservorio de quimioterapia en región pectoral izquierda, sin cambios de posición. No se observa lesiones óseas traumáticas ni destructivas evidentes.

IMPRESIÓN DIAGNÓSTICA:
Examen sin evidencias de diseminación torácica y sin cambios.